Tomografía computada de tórax

Hallazgos:
Tráquea y bronquios principales permeables. No se observan imágenes de condensación, derrame pleural ni nódulos pulmonares sospechosos. Pequeño nódulo cisural derecho de 4 mm con aspecto de linfonodo de aspecto benigno (imagen 120). Leve enfisema centrolobulillar, paraseptal apical derecho y bula lingular de hasta 27 mm. Corazón de tamaño normal. Pericardio sin alteraciones. Grandes vasos mediastínicos de trayecto y calibre normales. Ateromatosis calcificada aortocoronaria. No se observan linfonodos mediastínicos aumentados de tamaño. Leves cambios degenerativos de la columna dorsal.

Impresión:
Enfisema pulmonar leve bilateral. Ateromatosis aortocoronaria. Pequeño nódulo derecho con características de linfonodo, sin cambios.